Tomografía computada de tórax
ANTECEDENTES CLINICOS: Tu testicular. Etapificación. HALLAZOGS: Pulmones parcialmente insuflados. Arbol traqueo bronquial y ramas principales permeables. Traqueocele derecho. No se identifican claras imágenes de condensación. Nódulo de 2 mm en el segmento anterior del LID No se observa derrame pleural ni neumotórax. Corazón de tamaño normal, sin evidencias de derrame pericárdico. No se identifican linfonodos mediastínicos aumentados de tamaño. Incidentalmente, se identifica severa disminución de la densidad del parénquima hepático, compatible con infiltración grasa.
Impresión diagnóstica: Pequeño nódulo pulmonar derecho de naturaleza indeterminada. Esteatosis hepática difusa.